Tomografía computada de tórax

Hallazgos:
Aorta torácica de calibre y trayecto conservados en todos sus segmentos. Presenta engrosamiento parietal concéntrico en la región tubular, el cayado y aorta descendente principalmente en la mitad inferior hasta la aorta infrarrenal, con un área de mayor grosor de hasta 13 mm, que realza con el uso de contraste en fases venosa, compatible con cambios inflamatorios. También se observa un engrosamiento algo asimétrico de la arteria subclavia izquierda proximal. Medidas de la aorta: Segmento Medida (mm) Anillo valvular aórtico 23 Porción sinusal 37 Unión sino-tubular 30 Aorta ascendente proximal 43 Cayado aórtico 41 Aorta descendente 46 Tronco de la arteria pulmonar de 24mm de diámetro. No se observan cambios inflamatorios en la circulación pulmonar. Corazón de tamaño normal. El nacimiento de arterias coronarias es normal, sin engrosamientos parietales. Linfonodos mediastínicos de tamaño normal. Superficies pleurales y pericardio sin alteraciones. Árbol traqueo-bronquial principal permeable. Pulmones adecuadamente insuflados, sin imágenes de condensación ni nódulos. Esqueleto torácico sin lesiones.

Impresión:
Engrosamiento parietal aórtico y del tercio proximal de la arteria subclavia izquierda, compatible con vasculitis.